INFORME DE TC DE TÓRAX

HALLAZGOS:
Árbol traqueo-bronquial principal permeable. En el segmento anterior del LSD se identifican dos nódulos triangulares de 4 y 5 mm, posiblemente linfonodos intrapulmonares. No se observan imágenes de condensación . Superficies pleurales y pericardio sin alteraciones. Corazón de tamaño normal. Grandes vasos mediastínicos de trayecto y calibre normales. No se observan linfonodos mediastínicos aumentados de tamaño. Esqueleto torácico sin lesiones traumáticas ni infiltrativas evidentes. No se demostró presencia de costilla cervical. Troncos supraaórticos de calibre normal, como variante de origen dependiente de la vertebral izquierda del arco aórtico, no se observa evidencias de compresión arterial ni venosa a nivel del opérculo torácico en este estudio.

IMPRESIÓN:
Nódulos pulmonares en el LSD, con aspecto de linfonodos.